TC de tórax

Antecedentes:
Descartar TEP. Poliadenopatías en estudio.

Descripción de hallazgos:
Se obtiene adecuada opacificación de la arteria pulmonar y sus ramas principales. Defecto de llene en una rama para el segmento lingular inferior, sospechoso de tromboembolismo pulmonar. No identifico otras imágenes sospechosas de trombos en el árbol arterial pulmonar. Tronco de la arteria pulmonar de calibre conservado, con leve compresión hacia su aspecto más cefálico por un conglomerado de adenopatías. Pulmones hipoinsuflados. Vía aérea central principal permeable. No identifico focos de condensación. Nódulos sólidos de 7 mm y de 5 mm en lóbulo superior izquierdo y en língula inferior (imágenes 123 y 152 respectivamente). Atelectasia subsegmentarias en ambas bases pulmonares, mayores a izquierda. Corazón con leve dilatación de cavidades derechas. Calcificaciones en vasos coronarios. Pericardio fino, sin derrame. Leve derrame pleural bilateral. Aorta torácica de calibre normal, con placas parietales calcificadas en región sinusal, arco y aorta descendente. Algunas adenopatías y conglomerados en mediastino y segmentos visibles del cuello. P.ej. en región cervical visible en este estudio se identifican dos grandes masas - conglomerados que miden 50 x 46 mm y 84 x 54 mm en sus ejes axiales mayores a derecha e izquierda respectivamente, y otra lesión mediastínica de 39 x 35 mm localizada entre el arco aórtico y el tronco de la arteria pulmonar, comprimiendo este último previo a su bifurcación. Adenopatías paratraqueal inferior derecha e hiliares bilaterales de 12 mm. Columna dorsal con alteración difusa de su densidad y cambios degenerativos. Sonda enteral con extremo distal avanzada al abdomen.

Impresión:
Signos de tromboembolismo pulmonar de rama segmentaria de la língula inferior, de baja carga embólica. Masas - conglomerados de adenopatías cervicales bilaterales y en mediastino de aspecto neoplásico, esta última con leve compresión del tronco de la arteria pulmonar. Dilatación leve de cavidades cardiacas derechas. Leve derrame pleural bilateral. Nódulos pulmonares indeterminados. Ateromatosis coronaria y aórtica.